TC DE TÓRAX

HALLAZGOS:
Examen limitado por artefacto de movimiento respiratorio y estudio en expiración. Traquea y bronquios fuentes permeables, con algunas imágenes hipodensas compatibles con secreciones en el lumen de la tráquea. Condensación y atelectasia parcial de los lóbulos inferiores y segmento anterior del lóbulo superior derecho. Áreas de relleno alveolar periféricas en lóbulos superiores. Enfisema pulmonar paraseptal y centrolobulillar bilateral. Moderado derrame pleural derecho y leve a izquierda. No se observa neumotórax. Aorta torácica permeable y de calibre conservado, con placas de ateroma mixtas de superficie irregular en aorta descendente. Aumento de calibre del tronco de la arteria pulmonar hasta 35 mm. Corazón globalmente aumentado de tamaño. Calcificaciones en arterias coronarias. Linfonodos mediastínicos paratraqueales superiores e inferiores derechos e inferiores, paracardiacos derechos, subcarinales y prevasculares de hasta 18 mm. Catéteres venosos subclavio derecho y yugular izquierdo con extremo en vena cava superior. Hernia hiatal por deslizamiento. Sonda enteral con extremo infradiafragmatico.

IMPRESIÓN:
Condensación y atelectasia parcial de los lóbulos inferiores y lóbulo superior derecho. Moderado derrame pleural derecho y leve a izquierda. Adenopatías mediastínicas. Aumento de calibre del tronco de la arteria pulmonar, hallazgo que puede traducir hipertensión pulmonar. Cardiomegalia. Ateromatosis cálcica aórtica y de arterias coronarias, con placas de aspecto vulnerable en aorta descendente.